Tomografía computada de tórax

Descripción de hallazgos:
Examen técnicamente adecuado, con buena opacificación de la arteria pulmonar y sus ramas. No se observan defectos de llene en el árbol arterial pulmonar compatibles con trombos. Tronco de la arteria pulmonar de 25 mm de diámetro. Cámaras cardiacas de tamaño conservado, con relación VD/VI < 1. No se observa derrame pericárdico. Grandes vasos mediastínicos de trayecto y calibre normales. Ateromatosis aórtica y de vasos supraaórticos. Catéter venoso yugular derecho con extremo distal en unión cavo atrial. No se observan linfonodos mediastínicos aumentados de tamaño. Derrame pleural bilateral moderado, de mayor cuantía a derecha. No se identifica neumotórax. Árbol traqueo-bronquial principal permeable. Atelectasias parciales de ambos lóbulos inferiores, y subsegmentarias del lóbulo medio y língula. No se identifican nódulos pulmonares sospechosos en el parénquima evaluable. Extenso enfisema de los planos subcutáneos y musculares de la pared torácica que asciende disecando los distintos espacios cervicales. Leve neumomediastino. Esqueleto torácico sin lesiones de aspecto agresivo.

Impresión:
Sin evidencia de tromboembolismo pulmonar. Moderado derrame pleural bilateral, mayor a derecha. Atelectasias pasivas parciales de lóbulos inferiores. Extenso enfisema cervico-torácico y leve neumomediastino. Ateromatosis aórtica y supraaórtica.